Tomografía computada de tórax
Hallazgos: En el parénquima persisten las formaciones quísticas visibles en exámenes anteriores, sin cambios significativos. No se observan nódulos pulmonares, focos de condensación ni signos de compromiso intersticial. Grandes vasos de configuración y calibre conservado. No se observan linfonodos hiliares o mediastínicos aumentados de tamaño.
Impresión: Involución quística de metástasis pulmonares, sin cambios al comparar con estudio previo.